Informe de TC de tórax

Hallazgos:
Árbol traqueo-bronquial principal permeable. Pulmones sin imágenes de condensación ni nódulos sospechosos. Áreas de retículo subpleural en zonas declives de ambos hemicampos pulmonares, puede estar dado por fenómenos hipoventilatorios. Bandas atelectásicas bibasales. Superficies pleurales y pericardio sin alteraciones. Corazón de tamaño normal. Grandes vasos mediastínicos de trayecto y calibre normales. Escasa ateromatosis calcificada aórtica. No se observan linfonodos mediastínicos aumentados de tamaño. Fractura costal en el aspecto lateral del séptimo al décimo arco a derecha, no desplazadas.

Impresión diagnóstica:
Fracturas costales derechas. Bandas atelectásicas bibasales. Escasa ateromatosis aórtica.